TC de tórax
Descripción de hallazgos: Tráquea y bronquios permeables, de calibre conservado. No se observan imágenes de condensación. Pequeños nódulos pulmonares, al menos seis, no mayores de 4 mm. de contornos bien delimitados. Superficies pleurales y pericardio sin alteraciones. Corazón de tamaño normal Grandes vasos mediastinicos de trayecto y calibre normales. No se observan linfonodos mediastinicos aumentados de tamaño Esqueleto tóracico sin lesiones Linfonodos cervicales inferiores aumentados de tamaño, particularmente a izquierda, el mayor de ellos de 12 mm.
Impresión: Pequeños nódulos pulmonares de naturaleza indeterminada. Adenopatías cervicales inferiores.